Informe de TC de tórax

Descripción de hallazgos:
Árbol traqueo-bronquial principal permeable. Pulmones adecuadamente insuflados, sin imágenes de condensación. Estabilidad del nódulo sólido ubicado en el segmento basal lateral del LII, mide 6 mm (imagen 167). No han aparecido nuevos nódulos. Superficies pleurales y pericardio sin alteraciones. Corazón de tamaño normal. Calcificaciones coronarias. Grandes vasos mediastínicos de trayecto y calibre normales. Ateromatosis cálcica aórtica. No se observan linfonodos mediastínicos aumentados de tamaño. Esqueleto torácico sin lesiones infiltrativas ni traumáticas. Catéter venoso yugular derecho con extremo distal en vena cava superior.

Impresión diagnóstica:
Nódulo pulmonar izquierdo estable, sin aparición de nuevos nódulos. Resto del estudio sin cambios significativos.